Hallazgos: Examen técnicamente adecuado, con buena opacificación de la arteria pulmonar y sus ramas. No se observan defectos de llene en el árbol arterial pulmonar compatibles con trombos. Tronco de la arteria pulmonar de 27mm. de diámetro. Cámaras cardiacas de tamaño conservado, con relación VD/VI <1. Arteria carótida interna izquierda con origen en tronco braquicefálico, variante . Ateromatosis en vasos supraorticos, arco aórtico, aorta descendente. No se observan linfonodos mediastínicos aumentado de tamaño. Moderado derrame pericardico. Derrame pleural bilateral, moderado a derecha y laminar a izquierda. Árbol traqueo-bronquial principal permeable. Acentuado engrosamiento difuso de las paredes bronquiales, con colapso del lumen de los bronquios principales en espiración. Pulmones hipo insuflados, presentando atenuación heterogénea. Opacidades en vidrio esmerilado difuso, bilaterales, asociado a pequeños focos de condensación parcheados, de predominio en lóbulos superiores. Esqueleto torácico sin lesiones traumáticas ni infiltrativas evidentes.
Impresión: Examen sin evidencias de tromboembolismo pulmonar. Opacidades en vidrio esmerilado y pequeños focos de condensación que pueden estar en contexto de proceso infeccioso/inflamatorio. Alteración de la vía aérea caracterizada por bronco malacia y signos de bronquiolitis obliterativa. Derrame pleural bilateral, moderado a derecha y laminar a izquierda. Derrame pericardico moderado. Ateromatosis aortica y de vasos supraorticos.